Hallazgos: Examen limitado por artefacto de movimiento respiratorio y adquisición en espiración. Vía aérea principal permeable. Disminución de calibre de la tráquea superior hasta 6 mm, a nivel de la escotadura supraesternal y secuelas de traqueostomía. Secreciones en bronquios para los lóbulos inferiores. Derrame pleural derecho leve, mayor que en examen previo. Ha aumentado la atelectasia del lóbulo inferior derecho. No se observa nódulos sospechosos. Grandes vasos del mediastino permeables y de calibre conservado. Las venas yugulares, subclavias y porciones visibles de las venas axilares se encuentran permeables. Marcada dilatación de las venas profundas y superficiales de la región axilar y braquial próxima a derecha, concordante con el antecedente de fístula. Catéter yugular izquierdo con extremo distal en vena cava superior. Corazón aumentado de tamaño, con dilatación del VI hasta 61 mm y aumento de grosor de sus paredes. Calcificaciones coronarias. No se observa derrame pericárdico. No se identifica adenopatías mediastínicas. Alteración de la densidad ósea, que impresiona en contexto de enfermedad renal crónica. No se observa lesiones traumáticas ni destructivas.
Impresión: Leve derrame pleural derecho, mayor que en examen previo. Cardiomegalia, con dilatación e hipertrofia del VI. Estenosis traqueal superior de aspecto secuelar.